Tomografía computada de tórax

Descripción de hallazgos:
Árbol tráqueo-bronquial principal permeable. Grandes vasos mediastínicos de trayecto y calibre normales. El tronco de la arteria pulmonar mide 26mm Pulmones sin imágenes de condensación ni nódulos. Pequeña banda atelectásica basal izquierda. No se observa derrame pleural. No se observa linfonodos mediastínicos aumentados de tamaño. Corazón de tamaño normal. Incidentalmente se identifica una lesión focal hepática derecha de hasta 36mm que muestra realce heterogéneo con el medio de contraste.

Impresión diagnóstica:
Tomografía computada de tórax sin hallazgos significativos.